TC de tórax
Descripción de hallazgos: Tráquea y bronquios principales permeables. Foco de condensación nodular peribroncovascular del segmento basal lateral del lóbulo inferior izquierdo, sin cambios. Múltiples nódulos sólidos en todos los lóbulos pulmonares, de distribución aleatoria, algunos cavitados, se mantienen estables de tamaño y número. Enfisema centrolobulillar leve. Superficies pleurales y pericardio sin alteraciones. Corazón de tamaño normal. Grandes vasos mediastínicos de calibre de calibre normal. Calcificaciones en el tronco arterial braquiocefálico derecho. Catéter reservorio de quimioterapia en región pectoral derecha con extremo en vena cava superior. Pequeña hernia hiatal por deslizamiento. No se observan linfonodos aumentado de tamaño. Esqueleto torácico sin lesiones destructivas.
Impresión: Estabilidad de los nódulos pulmonares en seguimiento. Resto sin cambios significativos.